TC de tórax

Hallazgos:
Examen técnicamente adecuado, con buena opacificación de la arteria pulmonar y sus ramas. No se observan defectos de llene en el árbol arterial pulmonar compatibles con trombos. Tronco de la arteria pulmonar de 23 mm de diámetro. Cámaras cardiacas de tamaño conservado, con relación VD/VI < 1. Grandes vasos mediastínicos sin alteraciones. Ateromatosis parietal calcica aortica. No se observan linfonodos mediastínicos aumentados de tamaño. Superficies pleurales y pericardio sin alteraciones. Árbol traqueo-bronquial principal permeable. Pulmones adecuadamente insuflados. Se observa múltiples opacidades en vidrio esmerilado bilaterales y difusas, algo más prominentes hacia los lóbulos superiores. No se observan focos de condensación ni nódulos mayores a 3 mm. No se observa derrame pleural.

Impresión diagnóstica:
Los hallazgos descritos en relación al parénquima pulmonar impresionan estar en el contexto de etiología inflamatoria-infecciosa. Considerar posible infección por pneumocistis jirovecci o etiología viral.